INFORME DE TC DE TÓRAX
DESCRIPCIÓN DE HALLAZGOS: Árbol traqueobronquial principal permeable. Bronquiectasias cilíndricas basales derechas, de LM y língula. Parénquima pulmonar sin imágenes de condensación ni nódulos sospechosos. Algunos nódulos pulmonares inespecíficos menores de 4 mm. Nódulo benigno calcificado de 3 mm en el segmento posterior del LSD (Imagen 89). Superficies pleurales y pericardio sin alteraciones. Corazón de tamaño normal. Grandes vasos mediastínicos de trayecto y calibre normales. No se observa linfonodos mediastínicos aumentados de tamaño. Linfonodos prevasculares de 7 mm. No se aprecia lesiones óseas traumáticas ni destructivas. Pequeña hernia hiatal. Placas calcificadas en el origen del tronco celiaco y de la arteria mesentérica superior.
IMPRESIÓN: Bronquiectasias cilíndricas basales.